Descripción de hallazgos: Árbol traqueo-bronquial principal permeable. No se identifican imágenes de condensación ni nódulos pulmonares de aspecto sospechoso. Pequeño granuloma calcificado de 2 mm en língula. Imagen quística aérea aislada de 12 mm en segmento posterior del lóbulo superior derecho, inespecífica. Grandes vasos mediastínicos de calibre y trayecto normales. Superficies pleurales y pericardio sin alteraciones. Corazón de tamaño normal. No se identifican adenopatías mediastínicas ni axilares. Esqueleto torácico sin lesiones de aspecto agresivo evidentes. Imagen esclerótica en cuerpo vertebral de T7 con densidad de 1320 UH, con aspecto de un foco enostosis. Cambios degenerativos en columna dorsal.
Impresión: Examen sin evidencia diseminación torácica de primario conocido.